INFORME DE TC DE TÓRAX

ANTECEDENTES:
CA renal con metástasis pulmonares. TVP pierna derecha. Obs. TEP.

HALLAZGOS:
En el territorio vascular pulmonar no se observan defectos de llene que sugieran trombos. Tronco de la arteria pulmonar de calibre normal, mide 29 mm. Tráquea y bronquios de calibre normal, permeables. Múltiples nódulos pulmonares bilaterales de hasta 11 mm. No se identifican áreas de condensación. Bandas atelectásicas subsegmentarias bilaterales. No se observa derrame pleural. Corazón con adelgazamiento apical leve dilatación aneurismática. Defecto de llene apical ventricular de 17 mm, con caracteres de un trombo. Aorta de calibre y trayecto normal, con placas de ateroma calcificadas en las paredes. Placas de ateroma en arterias coronarias. Arteria subclavia derecha aberrante que como variante de la normalidad, con placas de ateroma parcialmente calcificada en origen. Adenopatías hiliares izquierdas de hasta 13 mm. Estructura ósea sin lesiones.

IMPRESIÓN DIAGNÓSTICA:
Examen sin evidencias de tromboembolismo pulmonar. Metástasis pulmonares e hiliares izquierdas. Secuelas de infarto al miocardio. Trombo apical ventricular izquierdo.